TC de tórax
Hallazgos: Árbol tráqueo-bronquial principal permeable. Grandes vasos mediastínicos de trayecto y calibre normal. Placas parietales aórticas y en vasos supraaórticos. Opacidades de relleno alveolar bilaterales, algunas de morfología nodular, asociadas a vidrio esmerilado peribronquial, de predominio en el lóbulo superior izquierdo. Opacidades en vidrio esmerilado periféricas en el lóbulo superior derecho. Densidades centrolobulillares bibasales, mayores a izquierda. Quistes subpleurales derechos de hasta 21 mm en el segmento anterior del lóbulo superior. Leve derrame pleural bilateral, mayor a derecha. No se observa linfonodos mediastínicos aumentados de tamaño. Corazón aumentado de tamaño, por dilatación del VI hasta 52 mm. Calcificaciones coronarias. Leve aumento difuso de tamaño de la glándula tiroides. Ascitis moderada.
Impresión: Opacidades de relleno alveolar bilaterales, que como primera posibilidad pueden ser de origen infeccioso. Parece menos probable compromiso secundario a vasculitis. Leve derrame pleural bilateral. Leve dilatación ventricular izquierda. Ateromatosis aortica, coronaria y de vasos supraaórticos. Ascitis.